Informe de TC de tórax

Hallazgos:
Tráquea y bronquios principales de calibre conservado, permeables. Se observan bronquiectasias varicosas en bronquios de nivel segmentario ambos lóbulos superiores, lóbulo medio, língula y ambos segmentos basales superiores, con un leve progreso del compromiso bronquial a nivel del lóbulo medio y lingula con respecto al examen previo. Además, se identifica un nódulo de aspecto sólido, en el segmento lateral del lóbulo medio, que mide 7 mm, calcificado. No se observa derrame pleural. Grandes vasos de trayecto conservado. La aorta ascendente mide 22 mm y la descendente mide 18 mm. El tronco de la arteria pulmonar mide 26 mm. Corazón de tamaño normal. Pericardio sin alteraciones. Se identifican adenopatías subaorticas y para traqueales, que miden hasta 11 mm.

Impresión:
Hallazgos compatibles con aspergilosis broncopulmonar alérgica, con leve mayor compromiso respecto a estudio previo.